Hallazgos:
Vía aérea central principal permeable. No se identifican imágenes de condensación. Opacidad nodular subpleural de 4 mm basal derecha parcialmente calcificado (imagen 231 serie 1 e imagen 225 Serie 3), inespecífico. No se observan otros nódulos pulmonares mayores 3 mm. Corazón de tamaño normal. Grandes vasos mediastínicos de calibre y trayecto conservados. Pericardio sin alteraciones. Engrosamientos pleurales parcialmente calcificados en región apical derecha y hacia el aspecto posterior segmento superior del LIDNo se identifican adenopatías mediastínicas ni axilares. Esqueleto torácico sin lesiones agresivas evidentes. Cambios degenerativos en columna axial.

Impresión:
Engrosamientos pleurales derechos parcialmente calcificados, inespecíficos, pudieran ser de origen cicatricial.